Informe de TC de tórax

Hallazgos:
Se logra adecuado contraste en arteria pulmonar y ramas principales, no observando defecto de llene sugerentes de trombos. Tronco pulmonar de diámetro conservado, mide 24 mm. Corazón de tamaño normal con adecuada relación de las cámaras ventriculares (VD / VI menor de 1). Finas calcificaciones coronarias. Aorta elongada, permeable y de calibre conservado. Troncos vasculares supraaórticos elongados, permeables. Linfonodos mediastínicos menores de 10 mm. Catéter venoso epicutáneo derecho con extremo distal en vena cava superior. Sonda enteral con extremo distal en cuerpo gástrico. Tráquea permeable. Engrosamiento bronquial difuso y disminución de calibre de los bronquios principales y segmentarios. Similar extensión y disminución en densidad las opacidades de lóbulos superiores, observando en este control vidrio esmerilado predominante donde antes se observaban focos de condensación. Hacia lóbulos inferiores los focos de condensación y bandas parenquimatosas con cierto respeto subpleural, persisten sin cambios significativos. No se observa derrame pleural ni pericárdico. Secuelas de fractura del tercio medio del cuerpo esternal, del 3º arco costal anterior derecho, del segundo arco anterior izquierdo y de los arcos costales posteriores izquierdos 5° al 8°. Pequeña hernia hiatal.

Impresión:
Opacidades pulmonares bilaterales que han disminuido en densidad hacia las regiones superiores y se mantienen estables hacia lóbulos inferiores, sugerentes de neumonía multifocal ya conocida (SARS-CoV2). Ateromatosis coronaria.